TC de tórax

Hallazgos:
Árbol traqueo-bronquial principal permeable. Pulmones adecuadamente insuflados, sin imágenes de condensación. Leve enfisema centrolobulillar. 2 nódulos pulmonares sólidos de hasta 4 mm en el LID. Un nódulo pulmonar de hasta 3 mm subpleural del LSI. Superficies pleurales y pericardio sin alteraciones. Corazón de tamaño normal. Grandes vasos mediastínicos de trayecto y calibre normales. No se observan linfonodos mediastínicos aumentados de tamaño. Quiste hepático de 20 mm del segmento VII.

Impresión:
Enfisema centrolobulillar. Pequeños nódulos pulmonares sólidos de naturaleza indeterminada.